Informe de TC de tórax

Hallazgos:
Arbol traqueobronquial principal permeable. No observo áreas de condensación, ni signos de hemorragia alveolar. Nódulo subpleural de 4 mm en el segmento ántero-medial del lóbulo inferior izquierdo. No hay adenopatías mediastínicas. Corazón y grandes vasos de calibre y trayecto normal. Pericardio fino. Esófago torácico de características normales. No hay adenopatías axilares ni supraclaviculares.

Impresión:
Pequeño nódulo pulmonar del lóbulo inferior izquierdo.